TC de tórax
Descripción de hallazgos: Tráquea y bronquios principales permeables. Pulmones poco insuflados, con algunos artefactos de movimiento en las bases lo que deterioran la calidad imagen. Atelectasias en lóbulo medio, segmento lingular inferior y en el aspecto posterior de ambos lóbulos inferiores. Quiste aéreo en la base del lóbulo inferior derecho de 20 mm. No se observan focos de condensación ni nódulos pulmonares de mayores de 5 mm. Mínimo derrame pleural bilateral. Corazón aumentado tamaño, con signos de dilatación auricular izquierda.. Cambios de reemplazo prótesis valvular aórtico y mitral. Leve derrame pericárdico. Dilatación del tronco de la arteria pulmonar mide 31mm. Pequeñas placas de ateroma cálcico en la aorta descendente. No se aprecian adenopatías ni colecciones significativas mediastínicas en este estudio no contrastado. Tampoco identifico burbujas aéreas en mediastino. Suturas metálicas esternales continúas. No se identifican colecciones en relación a la esternotomía. Vía venosa yugular derecha con extremo distal en vena cava superior. En segmentos visibles de abdomen se observan cálculos intra vesiculares.
Impresión diagnóstica: Ateromatosis aórtica, sin calcificaciones en aorta ascendente. Cambios postquirúrgicos de reemplazo valvular aórtico y mitral, sin identificar grandes colecciones en este estudio no contrastado. Leve derrame pleural bilateral y pericárdico. Dilatación del tronco de la arteria pulmonar. Cardiomegalia.